INFORME DE TC DE TÓRAX

HALLAZGOS:
Arbol traqueo bronquial principal permeable. Pulmones adecuadamente insuflados, sin focos de condensación. Nódulos pulmonares bilaterales pequeños (al menos 10) que miden entre 3 y 4 mm. Superficies pleurales y pericardio sin alteraciones. Corazón de tamaño normal. Grandes vasos mediastinicos de trayecto y calibre normales. Placa de ateroma calcificadas aórticas. En el esófago torácico, en su tercio medio, aproximadamente a nivel de T5 se observan un engrosamiento nodular, de bordes bien definidos, de 15 mm, dependiente de la pared anterior esofágica, de aspecto no agresivo. No se observan linfonodos mediastínicos aumentado de tamaño. Esqueleto torácico sin lesiones.

IMPRESIÓN DIAGNÓSTICA:
Lesión nodular intramural del esófago medio, de aspecto no agresivo. Considerar dentro de las posibilidades diagnósticas un leiomioma o un GIST. Pequeños nódulos pulmonares de naturaleza indeterminada, posiblemente de naturaleza benigna. Ateromatosis aórtica.